HALLAZGOS: Vía aérea principal permeable. Pequeño nódulo de 2 mm en el segmento basal anterior del lóbulo inferior derecho. No se observa derrame pleural ni neumotórax. Grandes vasos mediastínicos de trayecto y calibre conservados, con placas de ateroma parietales calcificadas aórticas. Aumento de tamaño del ventrículo derecho. Calcificaciones en arterias coronarias. No se observan linfonodos mediastínicos aumentados de tamaño. Aumento de tamaño de la glándula tiroides con algunos nódulos, especialmente en el lóbulo izquierdo. Pequeña hernia hiatal por deslizamiento. Hernia diafragmática posterior bilateral con contenido adiposo.
IMPRESIÓN: Pequeño nódulo pulmonar del lóbulo inferior derecho de naturaleza indeterminada, estable en tamaño. Ateromatosis cálcica aórtica y de arterias coronarias. Leve aumento de tamaño del ventrículo derecho. Bocio nodular.